Informe de TC de tórax

Hallazgos:
Árbol traqueo bronquial principal permeable. No se observa imágenes de condensación ni nódulos pulmonares sospechosos. Atelectasia subsegmentaria basal izquierda. Superficie pericardica sin alteraciones. Corazón de tamaño normal. Grandes vasos mediastínicos de calibre y trayecto normal. Tronco de la arteria pulmonar de 20 mm. Ateromatosis de la aorta. No se observa linfonodos mediastínicos aumentados de tamaño. Glándula tiroides sin alteraciones. Catéter venoso subclavio izquierdo, con extremo distal en vena cava superior. Esqueleto torácico sin lesiones traumáticas ni infiltrativas evidentes.

Impresión diagnóstica:
Sin evidencias de diseminación metastásica de primario conocido intratorácica. Ateromatosis aórtica.